TC de tórax
Hallazgos: Árbol tráqueo-bronquial principal permeable. Grandes vasos mediastínicos de trayecto y calibre normal. Pulmones bien insuflados. Enfisema centrolobulillar y paraseptal moderado de predominio en lóbulos superiores. Nódulo de 2 mm en segmento superior de LII. Pequeños granulomas calcificados. No se observa derrame pleural. No se observa linfonodos mediastínicos aumentados de tamaño. Corazón de tamaño normal. Tiroides aumentada de tamaño a expensas de lóbulo izquierdo con realce heterogéneo y de aspecto nodular.
Impresión: Pequeño nódulo pulmonar de naturaleza indeterminada. Enfisema pulmonar moderado. Bocio nodular izquierdo. Se sugiere estudiar de forma dirigida.